Informe de TC de tórax
Descripción de hallazgos: Tráquea y bronquios permeables. Pequeñas opacidades nodulares sin cambios al comparar con estudios anteriores. No se observan focos de condensación ni derrame pleural. Grandes vasos del mediastino de trayecto y calibre conservado. Corazón de tamaño normal. No se observan adenopatías hiliares o mediastínicas. No se observan adenopatías cervicales y/o axilares. Cambios quirúrgicos con prótesis mamarias. Elementos de osteosíntesis en el húmero derecho. En el cuerpo esternal se observa un compromiso esclerótico en la región media. También se observa esclerosis en el aspecto anterior de la cuarta y quinta costilla derecha.
Impresión diagnóstica: Focos de esclerosis ósea en el cuerpo esternal y costales derechas, que puede corresponder un compromiso óseo secundario. Resto del estudio sin cambios.